Hallazgos: Vía aérea central permeable. No se observa focos de condensación ni nódulos sospechosos. Nódulo poligonal subpleural de 3 mm en LM (imagen 172) con aspecto de linfonodo intrapulmonar. Bandas atelectásicas subsegmentarias en ambos lóbulos inferiores y LM. Elevación del hemidiafragma derecho. Superficies pleurales y pericardio sin alteraciones. Corazón de tamaño normal. Grandes vasos mediastínicos de trayecto y calibre normal. No se observa adenopatías mediastínicas. Esqueleto torácico sin lesiones de aspecto agresivo. Cálculo de 2 mm en grupo calicial medio derecho, no obstructivo. Cambios degenerativos de la columna vertebral. Barras y material de fijación en porción visible de columna lumbar baja.
Impresión: Bandas atelectásicas subsegmentarias bibasales y elevación del hemidiafragma derecho. Considerar en contexto de síndrome de pulmón encogido dado antecedentes clínicos. Nefrolitiasis derecha no obstructiva.